Informe de TC de tórax
Descripción de hallazgos: Árbol tráqueo-bronquial principal permeable. Pulmones bien insuflados, sin imágenes de condensación ni nódulos. Opacidades reticulares periféricas, sin un gradiente definido, asociado a bronquiectasias cilíndricas de predominio en segmentos basales, mayor a derecha, con pequeña área de panalización en segmento anterior del LSI. No se observa derrame pleural. Almohadillas grasas extrapleurales prominentes a nivel de los segmentos superiores de ambos lóbulos inferiores. No se observa linfonodos mediastínicos aumentados de tamaño. Grandes vasos mediastínicos de trayecto normal. El tronco de la pulmonar mide 34 mm. Corazón con aumento de tamaño de las cavidades derechas.
Impresión: Signos de enfermedad pulmonar intersticial difusa fibrosa, sin características típicas de UIP. Cardiomegalia de predominio derecho y aumento de calibre del tronco de la arteria pulmonar sugerente de hipertensión pulmonar.